TC de tórax

Hallazgos:
Los pequeños nódulos pulmonares bilaterales visibles en dicho examen no han variado de tamaño. No se han agregado nuevos nódulos pulmonares. Nódulos calcificados en el segmento apical del lóbulo superior derecho de aspecto residual. Uno de ellos Ganglios mediastínicos para traqueales calcificados. Cámaras cardiacas de tamaño normal. Calcificaciones en arterias coronarias.

Impresión diagnóstica:
Pequeños nódulos pulmonares bilaterales estables en tamaño. Nódulos calcificados de aspecto residual.